Hallazgos:
Vía aérea: sin alteraciones. Pulmon: Opacidad focal de 13 mm de diámetro y contorno mal definido en el segmento apicoposterior del LSI. Tres nódulos de aproximadamente 3 mm en el segmento apicoposterior del LSI. Nódulo de 2,7 mm en el segmento basal lateral del LII. Nódulo de 2,7 mm en el segmento superior del LID. Dos nódulos en el segmento posterior del LSD de 3,7 mm y 2 mm. Mediastino: Linfonodos menores de 10 mm de diámetro en el eje menor en situación precarinal, aortopulmonar y subcarinal. Grandes vasos mediastinicos sin alteraciones, salvo una variante anatómica (arteria subclavia derecha aberrante).